TOMOGRAFÍA COMPUTADA DE TÓRAX
HALLAZGOS: Se comprueba la existencia de una enfermedad pulmonar difusa, caracterizada por un patrón de atenuación en vidrio esmerilado, de distribución preferentemente central con respeto cortical sin características de especificidad. No se asocia a derrame pleural. No se observa adenopatía hiliares ni mediastínicas. Las cámaras cardiacas se observan de tamaño normal. El árbol traqueo bronquial principal se observa permeable.
IMPRESIÓN DIAGNÓSTICA: Enfermedad pulmonar difusa con patrón predominante en vidrio esmerilado sin características de especificidad.